HALLAZGOS:
Hemoptisis en paciente tabáquico. Afebril, IPA 8. No se cuenta con exámenes previos. Hallazgos. Aorta torácica permeable y de calibre normal. No se observa signos de sangrado activo en el tórax, tampoco dilatación de arterias bronquiales. Troncos supraaórticos permeables y de calibre normal, así como el origen de la arteria mesentérica superior y arterias renales. Las arterias que normalmente conforman el tronco celíaco emergen en forma independiente de la aorta infradiafragmática. Tronco arterial pulmonar de calibre normal, no se observan defectos de llenado que sugieran trombos en sus ramas centrales. Corazón de tamaño normal, no se observa derrame pericárdico. Tampoco derrame pleural. No se observaron adenopatías. Vía aérea principal permeable. Foco de de relleno alveolar y vidrio esmerilado confluentes que comprometen los segmentos apical y anterior del lóbulo superior derecho, otros foco pequeños de vidrio esmerilado en los restantes segmentos del mismo lóbulo y en el lóbulo medio, en este último con distribución centrolobulillar. Quiste aéreo de pared fina en el segmento apical del lóbulo superior derecho, de 7 mm, inespecífico. Sin lesiones óseas de carácter agresivo. Disminución difusa de la densidad hepática, compatible con esteatosis. Cálculo renal izquierdo de 3 mm, sin hidronefrosis.

IMPRESIÓN:
Focos de vidrio esmerilado en el pulmón derecho, con mayor compromiso del lóbulo superior, que, dados los antecedentes, son compatibles con hemorragia alveolar.